INFORME DE TC DE TÓRAX
DESCRIPCIÓN DE HALLAZGOS: Vía aérea principal permeable. Leve dilatación bronquial a derecha. Focos de condensación que comprometen principalmente los segmentos basales de los lóbulos inferiores, mayor a derecha y en menor medida, la língula. También se observa otros pequeños focos en vidrio esmerilado y de relleno alveolar peribroncovasculares mal definidos en el lóbulo superior derecho, lóbulo medio y segmento apicoposterior del lóbulo superior izquierdo. Derrame pleural laminar bilateral. Grandes vasos del mediastino permeables y de calibre conservado, con calcificaciones parietales aórticas y en troncos supraaórticos. Corazón con signos de crecimiento de la aurícula izquierda. Calcificaciones coronarias. No se observa derrame pericárdico. Linfonodos mediastínicos de tamaño normal. No se observa adenopatías hiliares. Leve dilatación de la vía biliar intra y extrahepática de hasta 8 mm. No se observa lesiones óseas destructivas. Cambios de aspecto degenerativo columna dorsal.
IMPRESIÓN: Hallazgos compatibles con neumonía multifocal. Derrame pleural laminar bilateral. Ateromatosis aortocoronaria y de troncos supraaórticos.